Descripción de hallazgos: Árbol traqueobronquial principal permeable. No se observan focos de condensación ni nódulos pulmonares de aspecto sospechoso. Pleura y pericardio sin alteraciones. Aorta torácica de calibre normal. Leve dilatación del tronco de la arteria pulmonar, mide 29 mm. Corazón de tamaño normal. No se observan linfonodos mediastínicos aumentados de tamaño. No se identifican lesiones óseas de aspecto agresivo. Cambios degenerativo de columna dorsal.
Impresión: Estudio sin evidencia de diseminación torácica.